TC DE TÓRAX
HALLAZGOS: Árbol tráqueo-bronquial principal permeable. Grandes vasos mediastínicos de trayecto y calibre normal. Corazón de tamaño normal. No se observa derrame pericárdico. No se observa linfonodos mediastínicos aumentados de tamaño. Pulmones bien insuflados, sin focos de condensación. Múltiples nódulos calcificados de predominio en segmentos apicales de ambos lóbulos superiores y en segmento superior del lóbulo superior derecho, de hasta 15 mm de diámetro mayor, con imágenes cicatriciales apicales y bronquiectasias por tracción. No se observa derrame pleural ni neumotórax.
IMPRESIÓN: Imágenes cicatriciales en segmentos superiores bilaterales asociado a múltiples nódulos calcificados compatible con TBC antigua.